Tomografía computada de tórax
Descripción de hallazgos: Árbol traqueo-bronquial principal permeable, con engrosamiento difuso de las paredes bronquiales. Secreciones en el lumen de la tráquea y bronquio fuente izquierdo. Algunas imágenes de impactación mucosa en la vía aérea distal. Pulmones adecuadamente insuflados, con nódulos centrolobulillares, algunos con disposición en árbol en brote en el segmento posterior de lóbulo superior derecho, asociado a opacidades de relleno alveolar multifocales, la de mayor tamaño en el segmento lingular inferior. Leve enfisema centrolobulillar y paraseptal, de predominio en lóbulos superiores. Superficies pleurales y pericardio sin alteraciones. Corazón de tamaño normal. Grandes vasos mediastínicos de trayecto y calibre normales. Ateromatosis calcificada aorto-coronaria, con compromiso de troncos supraórticos. No se observan linfonodos mediastínicos aumentados de tamaño. Espondilosis dorsal.
Impresión: Pequeños focos de relleno alveolar bilaterales y signos de bronquiolitis infecciosa. Leve enfisema pulmonar. Ateromatosis aortocoronaria.